TC de tórax

Hallazgos:
Árbol tráqueo-bronquial principal permeable. Grandes vasos mediastínicos de trayecto y calibre normal. Aorta con calcificaciones parietales. Pulmones bien insuflados, sin sombras de condensación. Nódulo de 3 mm y otro de 2 mm en el segmento anterior del lobulo superior derecho. Nódulo de 3 mm en el segmento superior del lobulo inferior derecho, paracisural. Nódulo de 3mm de diámetro calcificado, en segmento basal lateral del lóbulo inferior derecho. Nodulo de 3 mm en el segmento en el segmento basal anteromedial del lobulo inferior izquierdo. Nodulo de 2 mm en el segmento anterior del lobulo superior izquierdo. Dos focos de atenuación en vidrio esmerilado de 1cm de diámetro en segmentos anterior basal y anteromedial basal de ambos lóbulos inferiores, de aspecto inespecifico. No se observa derrame pleural. No se observa linfonodos mediastínicos aumentados de tamaño. Corazón de tamaño normal. Estructura ósea sin alteraciones

Impresión:
Nódulo calcificado de aspecto benigno en segmento descrito. Pequeños nodulos y focos de atenuación en vidrio esmerilado de naturaleza indeterminada.